Tomografía computada de tórax
Hallazgos: Examen técnicamente limitado con artefactos de movimiento a nivel de las bases pulmonares, sin embargo existe adecuada opacificación de la arteria pulmonar y sus ramas. No se observan defectos de llene en el árbol arterial pulmonar compatibles con trombos. Tronco de la arteria pulmonar de 26 mm de diámetro. Cámaras cardiacas de tamaño conservado, con relación VD/VI < 1. Resto de grandes vasos mediastínicos sin alteraciones en este estudio. No se observa linfonodos mediastínicos aumentados de tamaño. No se observa derrame pleural. Derrame pericardico laminar. Árbol traqueo-bronquial principal permeable, presenta algunas secreciones a nivel del segmento inferior de la tráquea. Persisten opacidades en vidrio esmerilado difusas bilaterales y pequeños focos de relleno alveolar en ambas bases, de significativa menor cuantia respecto a estudio previo. Esqueleto torácico sin lesiones traumáticas ni infiltrativas evidentes. Sonda enteral avanzada hacia el abdomen, se encuentra acodada en duodeno, con extremo en estomago. Vesicula biliar sobredistendida, de pared fina, sin cambios inflamatorios del tejido adiposo peri vesicular.
Impresión: Examen sin evidencias actuales de tromboembolismo pulmonar. Persisten opacidades en vidrio esmerilado y algunos focos de relleno alveolar, de menor cuantía respecto a estudio previo. Sobredistensión vesicular, hallazgo inespecífico, podría estar en contexto de ayuno prolongado.